Tomografía computada de tórax

Hallazgos:
Árbol traqueo-bronquial principal permeable. No se observa imágenes de condensación. Nódulo pulmonar calcificado de 4 mm ubicado en la língula (imagen 112) sin cambios. No se observan nuevos nódulos. Superficies pleurales y pericardio sin alteraciones. Corazón de tamaño normal. Arteria carótida común derecha de trayecto tortuosos, resto de vasos mediastínicos de trayecto y calibre conservados. No se observa linfonodos mediastínicos ni axilares aumentados de tamaño. Esqueleto torácico sin lesiones óseas traumáticas ni infiltrativas evidentes. Reservorio de quimioterapia en región pectoral derecha, con extremo distal en aurícula derecha. Imagen ovalada hipodensa en lóbulo tiroideo derecho.

Impresión diagnóstica:
Examen sin cambios respecto a estudio previo.